Hallazgos:
Leve artefacto de movimiento respiratorio. Adecuado contraste a nivel de arteria pulmonar y ramas segmentarias. Defecto de llene central en la rama para el segmento basal lateral del lóbulo inferior derecho compatible con trombo. Arteria pulmonar de calibre conservado, mide 27 mm a nivel del tronco. Cámaras cardiacas de tamaño normal, sin desviación de septo y con relación VD/VI menor a 1. No se observa derrame pericárdico. Aorta de calibre normal, con placas de ateroma parcialmente calcificadas, destacando placa hipodensa de superficie irregular en el arco. Finas calcificaciones en el plano valvular aórtico. Algunos linfonodos paracardiacos derechos de hasta 4 mm. Árbol tráqueo-bronquial principal permeable. Pequeñas opacidades de relleno alveolar en la periferia de lo lóbulos inferiores y lóbulo medio, inespecíficas. Engrosamiento septal pulmonar bilateral asociado a tenues opacidades en vidrio esmerilado de distribución en parche. No se observa derrame pleural.

Impresión:
Tromboembolismo pulmonar segmentario derecho de aspecto agudo sin signos de sobrecarga ventricular derecha. Ateromatosis cálcica de la aorta con placa de aspecto vulnerable en el arco. Algunos signos de edema intersticial pulmonar.